TC de tórax
Descripción de hallazgos: Vía aérea principal permeable. No se observa focos de condensación ni nódulos pulmonares sospechosos. No se observa derrame pleural. Grandes vasos del mediastino calibre conservado. La aorta torácica no presenta placas ateromatosas calcificadas. Corazón de tamaño normal. No se observa derrame pericárdico. Calcificaciones coronarias y stent en arteria DA. Linfonodos mediastínicos de tamaño normal. Esqueleto torácico sin lesiones destructivas.
Impresión diagnóstica: Ateromatosis coronaria.